Tomografía computada de tórax
Hallazgos: Árbol tráqueo-bronquial principal permeable. Tubo traqueal bien posicionado. Focos de relleno alevolar bilateral mayor en la língula y lóbulos inferiores, de predominio periférico asociado a aumento de densidad en vidrio esmerilado adyacentes. No se observan nódulos pulmonares. Grandes vasos mediastínicos de trayecto y calibre normal. Derrame pleural bilateral leve con un lóbulo que se ubica en la región lateral izquierda en relación al foco de condensación de la língula. No se observa linfonodos mediastínicos aumentados de tamaño. Corazón de tamaño normal.
Impresión: Focos de condensación pulmonar bilateral, mayor a izquierda. Derrame pleural bilateral leve con un pequeño lóbulo lateral izquierdo.